Tomografía computada de tórax

Descripción de hallazgos:
Árbol traqueo-bronquial principal permeable. Pequeños nódulos del lóbulo superior derecho descritos previamente, sin cambios. No han aparecido nódulos. No identifico focos de condensación. Superficie pleural y pericardio sin alteraciones Grandes vasos mediastínicos permeables y de calibre conservado. Persiste leve dilatación de arterias bronquiales sin cambios. Corazón de tamaño normal. No se observa linfonodos mediastínicos mayores a 10 mm. Reservorio quimioterapia en pectoral derecho con extremo distal de catéter en vena cava superior. No se observa lesiones óseas destructivas. Muy pequeña hernia hiatal por deslizamiento.

Impresión:
Pequeños nódulos pulmonares del lóbulo superior derecho, sin cambios.